TC de tórax
Descripción de hallazgos: Árbol traqueo-bronquial principal permeable. No se observan nódulos sospechosos. No se observan imágenes de condensación. Superficies pleurales y pericardio sin alteraciones. Corazón de tamaño normal. Ateromatosis aórtica y coronaria Grandes vasos mediastínicos de trayecto y calibre normales. No se observan linfonodos mediastínicos aumentados de tamaño. Linfonodo calcificado subcarinal. Esqueleto torácico sin lesiones traumáticas ni infiltrativas evidentes.
Impresión: Examen sin evidencias de diseminación intratorácica. Ateromatosis aórtica y coronaria.